Hallazgos: Árbol traqueo-bronquial principal permeable. No se observan imágenes de condensación Se identifica un pequeño nódulo sólido de 3 mm en el segmento lingular superior del lóbulo superior izquierdo (serie 1, imagen 169) , otro nódulo 2 mm en el segmento lateral del lóbulo medio (serie 1, imagen 197) y de 4 mm de segmento basal lateral del lóbulo inferior izquierdo, de similares tamaño con respecto a examen previo de marzo de 2013. No han aparecido nuevos nódulos No se observa derrame pleural ni pericárdico. Corazón de tamaño normal. Linfonodos hiliares y mediastínicos de tamaño normal. Esqueleto torácico sin lesiones traumáticas ni infiltrativas. Hernia de Bochdalek derecha, con contenido adiposo.
Impresión: Control de nódulos pulmonares bilaterales, estables desde el año 2013.